ANTECEDENTES: Anemia aplásica. Neutropenia febril.
DESCRIPCIÓN DE HALLAZGOS: Vía aérea permeable. Banda atelectásicas gruesas basales bilaterales. No se observan focos de condensación. Persisten pequeños nódulos bilaterales descritos previamente, el mayor de ellos de 6 mm en el lóbulo inferior derecho sin variaciones. Han aparecido numerosos pequeños nódulos de 2- 3 mm bilaterales de contornos bien delimitados. No se observa derrame pleural. Vía venosa en vena cava superior. Aorta torácica trayecto y calibre conservado. Arteria pulmonar de calibre normal. Corazón de tamaño normal. Pericardio un leve cantidad líquido. Linfonodos hiliares y mediastínicos de tamaño normal. Esófago sin lesiones. Estructura ósea sin hallazgos. En las partes blandas de la pared torácica no se reconocen alteraciones.
IMPRESIÓN DIAGNÓSTICA: Bandas atelectásicas basales bilaterales. Aparición de pequeños nódulos pulmonares bilaterales cuya naturaleza no puedo precisar.